INFORME DE TC DE TÓRAX

HALLAZGOS:
Arbol traqueo bronquial principal permeable, con ocupación por secreciones de los bronquios interlobar y lobar superior del pulmón izquierdo. Han aumentado en tamaño y número los múltiples nódulos pulmonares, de modo que la masa descrita en situación parahiliar izquierda actualmente mide 8.6 cm y un nódulo del segmento anterior del lóbulo superior derecho que en el estudio previo medía 1.8 cm en el actual mide 3.6 cm de diámetro mayor, en el resto de los campos pulmonares también se observa aparición de múltiples nódulos y aumento de tamaño de los ya existentes. Engrosamiento del intersticio axial y periférico comprometiendo la língula y lóbulo inferior izquierdo, que pudiera reflejar linfangitis carcinomatosa. Ha aparecido derrame pleural izquierdo, de leve cuantía. Marcapasos en pared torácica superior izquierda, con electrodo a nivel del ventrículo derecho. Adenopatías mediastínicas de hasta 10 mm en ventana aortopulmonar. Arteria pulmonar de calibre normal. No observo derrame pericárdico. Voluminosa hernia hiatal.

IMPRESIÓN:
Control de enfermedad neoplásica diseminada, con múltiples implantes secundarios pulmonares y signos de progresión respecto a estudio previo.